Informe de TC de tórax
Descripción de hallazgos: Árbol tráqueo-bronquial principal permeable. Pulmones bien insuflados, sin imágenes de condensación. Persisten líneas reticulares de predominio periférico y basal, con presencia de bronquiolectasias por tracción hacia los segmentos basales, sin identificarse panalización, sin variaciones respecto a estudio previo. No se observan áreas de atenuación en vidrio esmerilado ni nódulos pulmonares mayores de 4 mm.. Opacidad nodular en segmento apical del LSD, de 5 mm, adosado a la pleura, sin cambios. No se observa derrame pleural. No se observa linfonodos mediastínicos aumentados de tamaño. Grandes vasos mediastínicos de trayecto y calibre normal. Ateromatosis cálcica aórtica. Corazón de tamaño normal.
Impresión diagnóstica: Signos de enfermedad pulmonar intersticial difusa, no UIP, sin cambios significativos respecto a examen anterior. Opacidad nodular derecha, sn variaciones. Ateromatosis aórtica.